Informe de TC de tórax

Hallazgos:
Árbol traqueo- bronquial principal permeable. No se observan focos de condensación ni nódulos sospechosos. Atelectasias subsegmentarias en los lóbulos inferiores. Superficies pleurales y pericardio sin alteraciones. Corazón de tamaño normal. Ateromatosis cálcica de arterias coronarias. Grandes vasos mediastínicos de trayecto y calibre normales. Ateromatosis cálcica del arco aórtico. No se observa adenopatías mediastínicas. Esqueleto torácico sin lesiones traumáticas ni destructivas.

Impresión diagnóstica:
Ateromatosis cálcica aorto-coronaria.